Informe de TC de tórax

Hallazgos:
Valvula aórtica tricúspide. Raíz aórtica de calibre normal. Dilatación aneurismática de la aorta ascendente. Placas ateromatosas parcialmente calcificadas en toda la aorta torácica. No se identifican flaps de disección ni placas ulceradas. El nacimiento los troncos supraaórticos es normal. Al igual que la vena cava superior y su tributarias. Medidas de la aorta: Segmento Medida (mm) Anillo valvular aórtico 26 x 20 Porción sinusal 37 x 35 Unión sino-tubular 36 x 34 Aorta ascendente proximal 47 x 40 Aorta ascendente distal 44 x 44 Arco aórtico transverso 35 x 34 Arco aórtico distal 28 x 29 Istmo 28 x 31 Aorta descendente 27 x 25 Aorta infradiafragmática 23 x 25 Aorta a la altura del tronco celíaco 24 x 22 Aorta a la altura de la arteria mesentérica superior 19 x 17 Aorta a la altura de las arterias renales 17 x 16 Aorta infrarrenal 15 x 15 Tronco de la arteria pulmonar de calibre normal (25 mm de diámetro). Corazón de tamaño normal. No se identifican adenopatías mediastínicas, algunos linfonodos calcificados hiliares bilaterales. Superficies pleurales y pericardio sin alteraciones. Árbol traqueo-bronquial principal permeable. Algunas bandas atelectásicas subsegmentarias bibasales, Nódulos calcificados basales izquierdos y apical derecho. Opacidades en vidrio esmerilado y reticulares bibasales, mayor a izquierda, con escasos elementos de fibrosis (bronquiolectasias por tracción). Esqueleto torácico sin lesiones. Pequeña hernia diafragmática posterior derecha, de contenido graso, sin signos de complicación.

Impresión diagnóstica:
Aneurisma de la aorta ascendente. Ateromatosis aórtica. Signos de fibrosis cortical incipiente en lobulos inferiores.